INFORME DE TC DE TÓRAX
HALLAZGOS: Se obtiene contraste adecuado de la arteria pulmonar y sus ramas. El tronco se observa de calibre dentro de rangos normales. No se identifica defectos de llene sugerentes de trombo. Cámaras cardíacas de tamaño normal. Relación ventrículo derecho - ventrículo izquierdo menor a 1. Línea venosa con su extremo distal en aurícula derecha. Sonda transesofágica avanzada hasta abdomen. El árbol traqueo bronquial principal se observa permeable. No se observa focos de condensación. Algunas bandas atelectásicas en las bases. No se observa derrame. Tubo de traqueostomía en posición adecuada.